TOMOGRAFÍA COMPUTADA DE TÓRAX
HALLAZGOS: Árbol tráqueo-bronquial principal permeable. Pequeño traqueocele en relacion a la pared posterolateral de la traquea proximal Grandes vasos mediastínicos de trayecto y calibre normal. Ateromatosis cálcica aórtica. Pulmones bien insuflados, sin imágenes de condensación. En ambos ápices pulmonares se observan bandas cicatriciales. No se observa derrame pleural. No se observan adenopatías mediastínicas. Corazón de tamaño normal. Nódulo tiroídeo derecho, quistico con tabiques que realzan de 24 mm de diámetro.
IMPRESIÓN DIAGNÓSTICA: Sin evidencias de foco infeccioso pulmonar. Nódulo tiroídeo derecho.